Hallazgos: Artefacto de movimiento respiratorio, que degrada la calidad de la imagen. Adecuado contraste de arteria pulmonar y ramas principales. No se observa defectos de llene sugerentes de trombos. Tronco de la arteria pulmonar de calibre normal, mide aproximadamente 24 mm. Corazón de tamaño conservado, con una relación VD- VI menor a 1. Calcificaciones en arterias coronarias. Aorta torácica de calibre normal, con algunas placas de ateroma parietales mixtas y en troncos supraaórticos. Linfonodos mediastínicos de tamaño normal. Vía aérea principal permeable. No se observa focos de condensación. Atelectasias subsegmentarias en lóbulo medio, língula y lóbulos inferiores. No se observa derrame pleural. Fracturas costales anteriores bilaterales, algunas mínimamente desplazadas. Acuñamiento de cuerpo vertebral T10. Pequeña hernia hiatal por deslizamiento.
Impresión diagnóstica: Examen sin evidencias de tromboembolia pulmonar. Ateromatosis cálcica aortocoronaria y de troncos supraaórticos.